TC de tórax

Descripción de hallazgos:
Árbol traqueo-bronquial principal permeable. Derrame pleural bilateral, moderado a derecha y leve a izquierda, con atelectasia pasiva del parénquima pulmonar adyacente en ambos lóbulos inferiores. Derrame pericárdico de moderada cuantía. Corazón de tamaño normal. Calcificaciones coronarias. Aorta y arteria pulmonar de calibre normal. No se observa adenopatías mediastínicas. Leve acuñamiento anterior del cuerpo vertebral de T8 y aumento de la cifosis dorsal. PICC-line via subclavia derecha con extremo en aurícula ipsilateral. Sonda enteral con extremo en cámara gástrica.

Impresión diagnóstica:
Derrame pleural bilateral, mayor a derecha, con atelectasia pasiva de lóbulos inferiores. Ateromatosis coronaria. Leve acuñamiento anterior del cuerpo vertebral de T8.